TC de tórax

Hallazgos:
Se logra adecuado contraste a nivel de arteria pulmonar y ramas segmentarias. No se observan defectos de llene sugerentes de trombos. Arteria pulmonar a nivel de la bifurcación de calibre normal. Cámaras cardiacas de tamaño normal, sin desviación de septo y con relación VD/VI menor a 1. Árbol tráqueo-bronquial principal permeable. Pulmones bien insuflados, sin imágenes de condensación. Nódulo pulmonar de 3mm en segmento lingular superior. Grandes vasos mediastínicos de trayecto y calibre normal. No se observa derrame pleural ni neumotorax. No se observa linfonodos mediastínicos aumentados de tamaño.

Impresión diagnóstica:
Sin evidencia de tromboembolía pulmonar. Pequeño nodulo pulmonar de naturaleza indeterminada. Resto del examen sin hallazgos significativos.